Descripción de hallazgos:
Se cuenta con examen previo de mayo 2010 para comparar respecto del cual no hay cambios significativos, en particular con respecto al nódulo pulmonar de 4 mm. en el segmento postero basal del lóbulo pulmonar inferior derecho, el cual no ha modificado de tamaño, midiendo 4 mm., de naturaleza inespecífica. Volúmenes pulmonares conservados, sin identificarse áreas de opacidades en vidrio esmerilado, ni focos de condensación intraparenquimatoso. No han aparecido nódulos pulmonares ni masas intraparenquimatosas. Persiste escaso componente de enfisema paraseptal en el segmento apical del lóbulo superior derecho. Tráquea y bronquios fuentes de trayecto y calibre conservado. Corazón y grandes vasos de aspecto tomográfico habitual. No se identifican adenopatías mediastínicas, hiliares ni axilares. No hay signos de derrame pleural, neumotórax ni derrame pericárdico. El estudio en ventana ósea no demuestra lesiones. Incidentalmente se identifica nódulo tiroídeo de 1.4 cm. en el lóbulo derecho, que se sugiere estudiar en forma dirigida.

Impresión:
Control de nódulo pulmonar de naturaleza indeterminada, sin cambios respecto a estudio previo. Escaso componente de enfisema paraseptal en lóbulo superior derecho. Nódulo tiroídeo que se sugiere estudiar en forma dirigida.